INFORME DE TC DE TÓRAX

HALLAZGOS:
Árbol traqueo-bronquial principal permeable, con escasas mucosidades en tráquea. Pulmones adecuadamente insuflados, sin imágenes de condensación ni nódulos sospechosos. Mosaico bilateral tenue de predominio en lóbulos inferiores con aéreas de atrapamiento aéreo en cortes en espiración. Banda atelectásica lingular. Superficies pleurales y pericardio sin alteraciones. Corazón de tamaño normal. Calcificaciones coronarias. Grandes vasos mediastínicos de trayecto y calibre normales. Calcificaciones parietales aórticas. No se observa linfonodos mediastínicos mayores de 10 mm. Linfonodos retrocrurales de hasta 7 mm.. Esqueleto torácico sin lesiones traumáticas ni infiltrativas evidentes. Nódulo calcificado en lóbulo tiroideo derecho. Pequeño nódulo parcialmente calcificado de 7 mm en la región mamaria derecha.

IMPRESIÓN DIAGNÓSTICA:
Algunos signos de bronquiolitis constrictiva. Ateromatosis aórtica y coronaria. Pequeño nódulo tiroideo derecho.